TC de tórax
Hallazgos: Artefactos por movimiento respiratorio. Árbol traqueobronquial principal permeable. Nódulos y opacidades nodulares bilaterales de distribución peribroncovascular y periférica, de hasta 17 mm, algunos con atenuación en vidrio esmerilado y otros de mayor densidad, de contornos parcialmente delimitados. Opacidades en vidrio esmerilado en el segmento apical del LSD. Bandas atelectásicas bilaterales hacia las bases. Derrame pleural moderado leve, sin signos de organización. Corazón aumentado de tamaño a expensas principalmente de las aurículas. Stent en la porción proximal de la arteria coronaria derecha. Algunas placas de calcio en arteria circunfleja. Tronco de arteria pulmonar dilatado, mide hasta 38 mm. Arterias segmentarias dilatadas. Aorta de trayecto y calibre conservado con algunas placas de ateroma. No se observa linfonodos mediastínicos aumentados de tamaño. Fractura con acuñamiento anterior del cuerpo vertebral de T9. No-unión de fracturas de los arcos costales posteriores 6, 7 y 8 izquierdos. Algunas fracturas antiguas de los arcos costales anteriores izquierdos. Catéter venoso central yugular derecho con extremo distal en vena cava superior.
Impresión: Opacidades nodulares bilaterales que en el contexto de la paciente plantea una granulomatosis con poliangitis (Wegener), sin embargo la edad de presentación no es habitual para esta enfermedad, lo que puede plantear el diagnóstico diferencial con un compromiso infeccioso. Una neoplasia parece menos probable. Cardiomegalia. Signos de hipertensión pulmonar Derrame pleural bilateral moderado. Fractura por aplastamiento de T9